TOMOGRAFÍA COMPUTADA DE TÓRAX

ANTECEDENTES CLÍNICOS:
Historia de disfagia.

DESCRIPCIÓN DE HALLAZGOS:
Tráquea y bronquios permeables. No se observan focos de condensación o nódulos mayores de 3 mm. Granuloma calcificado en el lóbulo superior izquierdo. Cisura ácigos como variante. No se observa derrame pleural. Arteria pulmonar de calibre conservado. Aorta torácica trayecto y calibre normal. Placas de ateroma en la pared aórtica. Corazón de tamaño normal. No se observan adenopatías hiliares o mediastínicas. Linfonodos cervicales inferiores y axilares normales. Esófago de grosor y morfología conservada, sin engrosamientos parietales o dilatación. No se observan lesiones a la altura de la unión gastroesofágica. Hernia diafragmática posterior derecha con contenido adiposo. Estructura ósea sin lesiones destructivas o infiltrativas.

IMPRESIÓN:
No se evidencian lesiones parietales esofágicas. Aterosclerosis aórtica.